TOMOGRAFÍA COMPUTADA DE TÓRAX

HALLAZGOS:
Tráquea y bronquios permeables, de calibre normal. Leve a moderado derrame pleural derecho ubicado en la región dependiente del tórax, sin evidente tabicación. Pequeña burbuja aérea en el espesor del derrame pleural. Atelectasia pasiva del lóbulo medio. Ascenso del hemidiafragma derecho. No se observan nódulos pulmonares mayores de 3 mm. Grandes vasos de trayecto y calibre conservado. Arterioesclerosis aórtica y de arterias coronarias. Corazón de tamaño normal. Pericardio sin alteraciones. Linfonodos hiliares y mediastínicos de tamaño normal.

IMPRESIÓN DIAGNÓSTICA:
Leve a moderado derrame pleural derecho. Condensación atelectásica del lóbulo inferior asociado al derrame. Atelectasia pasiva del lóbulo medio. Ascenso del hemidiafragma derecho.